Informe de TC de tórax
Hallazgos: Árbol traqueo-bronquial principal permeable. Cambios postquirúrgicos de lobectomía media. No se observa imágenes de condensación. Persiste nódulo sólido de 7 mm en el segmento basal posterior del lóbulo inferior derecho (imagen 196), sin cambios significativos. No se observa derrame pleural. Corazón de tamaño normal. Grandes vasos mediastínicos de calibre trayecto normales. No se identifica linfonodos mediastínicos aumentados de tamaño. No se observa lesiones óseas traumáticas ni infiltrativas. Reservorio de quimioterapia en región pectoral derecha, con extremo distal en vena cava superior. Disminución difusa de la densidad hepática, compatible con esteatosis. Nódulo bien delimitado con densidad de partes blandas de 15 mm en el domo hepático derecho, sin cambios.
Impresión: Nódulo pulmonar derecho, sin cambios significativos respecto a examen previo.